INFORME DE TC DE TÓRAX

HALLAZGOS:
La masa central pulmonar derecha con invasión del mediastino no presenta cambios de morfología ni tamaño. También persiste la condensación en el lóbulo superior derecho sin cambios. Ha disminuido el vidrio esmerilado bilateral que se observaba en estudio previo del 16 de septiembre. Nódulo pulmonar basal derecho, sin variaciones. En el territorio vascular pulmonada no se observan defectos de llene que sugieran tromboembolismo. El tronco de la arteria pulmonar es de calibre normal. Corazón de tamaño normal. Pericardio sin alteraciones. Adenopatías mediastínicas sin cambios significativos. No se identifican lesiones óseas. Ha regresado el enfisema mediastínico de las partes blandas de la pared torácica izquierda.